TC de tórax
Hallazgos: Tráquea y bronquios principales permeables. Secreciones traqueales. Atelectasias subsegmentarias en lóbulo medio y língula. No se observan imágenes de condensación ni nódulos mayores de 3 mm. Superficie pleural y pericardio sin alteraciones. Corazón de tamaño normal. Vasos mediastínicos de calibre y trayecto normales. Algunas placas de ateroma calcificadas en la pared aórtica y en arterias coronarias. Adenopatías paraórticas derechas e izquierdas hasta 11 mm y yugular izquierda de 8 mm, todas de menor tamaño que en estudio previo. No se observan lesiones destructivas del esqueleto toráxico. Pequeño imagen nodular tiroidea izquierda de 9 mm. Pequeñas hernias diafragmáticas posteriores con contenido adiposo.
Impresión: Control de Ca gástrico. Disminución de tamaño de las adenopatías mediastínicas y cervicales izquierdas. Resto del examen no presenta cambios significativos para consignar.